TC de tórax
Descripción de hallazgos: Artefacto por movimiento respiratorio y cardíaco y adquisición en espiración, que disminuye la calidad de imagen. Adecuado contraste de la arteria pulmonar y sus ramas, no se observaron defectos de llenado que sugieran trombos. Tronco arterial pulmonar de calibre normal. Corazón aumentado de tamaño a expensas de VI. No se observa derrame pericárdico. Calcificaciones en arterias coronarias. Stent en arteria coronaria izquierda. Aorta de calibre normal, con placas de ateroma no calcificadas parietales. No se identificó derrame pleural ni adenopatías. Vía aérea principal permeable. Focos de vidrio esmerilado parcheados peribroncovasculares y periféricos, que predominan en las regiones superiores y medias de ambos pulmones. No se observa condensaciones. Nódulos calcificados en lóbulos superiores, benignos. Sin lesiones óseas de carácter agresivo. Fractura por acuñamiento del cuerpo vertebral D5. Aumento difuso de tamaño de la glándula tiroides. Nódulos hipodensos en ambos riñones, posiblemente quistes.
Impresión: Sin evidencias de tromboembolismo pulmonar. Neumonía multifocal, con caracteres sugerentes de neumonía por Covid 19. Dilatación ventricular izquierda. Ateromatosis aortocoronaria. Bocio difuso. Acuñamiento vertebral dorsal medio.